DESCRIPCIÓN DE HALLAZGOS:
Significativo artefacto de movimiento respiratorio, lo que limita la valoración. Árbol traqueo-bronquial principal permeable. Numerosos nódulos sólidos que comprometen ambos pulmones. Los de mayor tamaño: de 9 mm, en el segmento anterior del LSD (imagen 100); de 7 mm, en el segmento superior del LID (imagen 119); de 9 mm, en el segmento basal anteromedial del LII (imagen 129); de 5 mm, en el segmento basal lateral del LII (imagen 147). Opacidades subpleurales en ambos lóbulos inferiores, probablemente secundarias a hipoinsuflación. No se observan imágenes de condensación. Engrosamiento pleural difuso irregular de las superficies pleurales en forma bilateral, que compromete los recesos posteriores principalmente, asociado a leve derrame pleural bilateral. Pericardio sin alteraciones. Corazón de tamaño normal. Grandes vasos mediastínicos de trayecto y calibre normales. No se observan linfonodos mediastínicos aumentados de tamaño. Adenopatía hiliar derecha de 13 mm. Múltiples lesiones óseas líticas que comprometen todos los cuerpos vertebrales torácicos, algunos arcos costales y el esternón, con fracturas del 7° arco costal derecho y 10° izqueirdo, del cuerpo y manubrio esternal y aplastamiento del 6°, 7° y 11° cuerpo vertebral. Cambios postquirúrgicos en pared torácica anterior derecha.

IMPRESIÓN:
Numerosos nódulos pulmonares bilaterales asociados a engrosamiento y leve derrame pleural bilateral, sugerente de implantes secundarios. Múltiples lesiones líticas compatible con implantes que comprometen gran parte del esqueleto axial evaluado, con fracturas costales, esternal y de cuerpos vertebrales.